TC de tórax
Antecedentes clínicos: Shock. Policitemia vena. Obs tromboembolismo pulmonar.
Hallazgos: En el territorio vascular pulmonar no se observan defectos de llene que sugieran trombos. El tronco de la arteria pulmonar de calibre conservado. Corazón de tamaño normal, sin signos sobrecarga derecha. Aorta torácica trayecto y calibre conservado. Catéter venoso en vena cava superior. Linfonodos hiliares y mediastínicos de tamaño normal. Tráquea y bronquios permeables. Leve derrame pleural bilateral y atelectasia pasiva del parénquima pulmonar adyacente. No se observan focos de condensación o nódulos mayores de 5 mm. Estructura ósea sin lesiones. Enfisema de pared torácica y región cervical.
Impresión: Examen sin hallazgos sugerentes de tromboembolismo pulmonar. Leve derrame pleural bilateral y atelectasia pasiva adyacente. Enfisema de pared torácica.